Tomografía computada de tórax
Hallazgos: Vía aérea principal permeable. Imagen aérea paratraqueal posterior derecha, que puede corresponder a traqueocele o divertículo traqueal. Algunas bronquiectasias cilíndricas en língula y segmentos basales de los lóbulos inferiores. No se observan nódulos pulmonares de más 4 mm de diámetro. Superficies pleurales y pericárdicas sin alteraciones. No se observa derrame pleural. Grandes vasos mediastínicos de trayectos y calibres normales. El tronco de la arteria pulmonar mide 26 mm y la aorta ascendente mide 37 mm. No se observan linfonodos mediastínicos de más de 10 mm de diámetro. Linfonodo hiliar derecho calcificado. Esqueleto torácico sin lesiones destructivas. Cambios degenerativos a nivel de columna torácica.
Impresión: Bronquiectasias bilaterales.